Tomografía computada de tórax
Hallazgos: Arbol traqueo bronquial principal permeable. Nódulo de 5 mm en segmento ápico posterior de lóbulo superior izquierdo. Nódulo alargado de 7 mm en segmento lingular superior. Nódulo de 3 mm en segmento lateral del lóbulo medio. Derrame pleural derecho leve, con densidad cercana al agua y sin realce de las hojas pleurales. Colección hidroaérea con signos de estar lobulada, en la cavidad pleural izquierda, existiendo un bolsillo de unos 18 mm de espesor hacia posterior y de unos 22 mm de espesor hacia lateral, este último adyacente a un plano sutura tipo Stappler del parénquima pulmonar. Tubo de drenaje pleural en ubicación subpulmonar, en relación a derrame presente a este nivel. Existe pérdida de definición de los planos musculares de la pared torácica izquierda asociada a líquida y algunas burbujas de gas por debajo de la fascia, que pueden corresponder a cambios post quirúrgicos. En el mediastino hay numerosos linfonodos prevasculares, paratraqueales y subcarinales, que no superan los 10 mm de diámetro. La aorta y la arteria pulmonar se ven permeables y de calibre conservado. No observo derrame pericárdico.
Impresión: Control de colección pleural y abdominal operadas, persistencia de bolsillos hidroaéreos organizados en cavidad pleural izquierda. Cambios post quirúrgicos en pared torácica izquierda. Nódulos pulmonares, de aspecto indeterminado. Focos de relleno alveolar periféricos en el campo pulmonar izquierdo.